Informe de TC de tórax
Descripción de hallazgos: Arteria pulmonar adecuadamente contrastada (430 UH), aumentada de calibre, mide 33 mm a nivel del troco. No se observan defectos de llenado sugerentes de tromboembolismo pulmonar. Aorta de calibre normal. Como variante anatomica se observa vena cava izquierda superior persistente que drena en la auricula derecha. Corazon de tamaño normal. No se observa derrame pericardico. Linfonodos mediastinicos paratraqueales y prevasculares aumentados de tamaño hasta 15 mm. Traquea y bronquios principales permeables. Pulmones regularmente insuflados, con ascenso de hemidiafragma izquierdo. No se observan focos de condensación ni masas pulmonares. Finas atelectasias subsegmentarias basales. No se observa derrame pleural ni neumotorax.
Impresión: Examen sin signos de tromboembolismo pulmonar. Leve dilatación de la arteria pulmonar sugerente de hipertension pulmonar. Adenopatias mediastinicas.